TOMOGRAFÍA COMPUTADA DE TÓRAX
DESCRIPCIÓN DE HALLAZGOS: Aorta torácica permeable y de calibre conservado, con algunas placas de ateroma parietales calcificadas. Persiste extenso hematoma intramural que se extiende desde el arco hasta la aorta descendente a nivel de emergencia de las arterias renales, con leve compromiso del origen de la arteria subclavia izquierda. Pequeñas úlceras en la superficie anterior del hematoma de 2 mm, a nivel de la carina, sin cambios. Su espesor máximo se encuentra en el istmo y ha disminuido significativamente hasta 9 mm (previamente medía 19 mm). El máximo diámetro aórtico se observa en el cayado y es de 38 mm. Origen de los troncos arteriales principales permeables. Tronco de la arteria pulmonar de calibre normal. Corazón de tamaño conservado. Linfonodos mediastínicos levemente aumentados de tamaño, aunque más pequeños que en examen previo. No se observa derrame pleural ni neumotórax. Vía aérea central permeable. Bronquiectasias y cambios retráctiles en el lóbulo superior derecho. Tenues opacidades irregulares y en vidrio esmerilado en la periferia de los lóbulos inferiores. Nódulo pulmonar calcificado en el lóbulo superior izquierdo, benigno. Nódulo subpleural de 4 mm en el segmento ápico-posterior del lóbulo superior izquierdo y nódulo de 6 mm en el segmento basal posterior del lóbulo inferior izquierdo.
IMPRESIÓN: Hematoma intramural aórtico tipo B de Stanford con reabsorción parcial del hematoma parietal, sin signos de complicación. Lesión de aspecto cicatricial pulmonar en el lóbulo superior derecho. Nódulos pulmonares izquierdos de naturaleza indeterminada. Tenues opacidades en vidrio esmerilado en los lóbulos inferiores, inespecíficas.